Descripción de hallazgos:
Árbol traqueo-bronquial principal permeable. No se observa imágenes de condensación. Se identifica dos nódulos pulmonares sólidos, de bordes bien definidos, de 5 y 6 mm (imagen 189, 267), respectivamente, en el segmento basal anterior del lóbulo inferior derecho, que presentan estabilidad con respecto a su tamaño. No han aparecido nuevos nódulos pulmonares. Superficies pleurales y pericardio sin alteraciones. Vasos mediastínicos de trayecto y calibre conservados. No se observa linfonodos mediastínicos aumentados de tamaño. Reservorio de quimioterapia sobre el músculo pectoral mayor derecho con extremo distal de catéter en vena cava superior. Esqueleto torácico sin alteraciones traumáticas ni infiltrativas.

Impresión:
Nódulos pulmonares a derecha, con estabilildad en número y tamaño.